TC DE TÓRAX
HALLAZGOS: Examen limitado técnicamente por artefactos de movimiento respiratorio. Vía aérea principal permeable. Pequeño traqueocele. Pulmones hipoinsuflados, en ese contexto se observa vidrio esmerilado bilateral. Nódulo pulmonar apical derecho de 3 mm (imagen 29). No se observa nódulos sospechosos. Moderado derrame pleural izquierdo, con densidad líquido, sin signos de loculación y leve derrame a derecha. Atelectasia del lóbulo inferior izquierdo. Bandas atelectásicas en língula bibasales. Corazón aumentado de tamaño, sin derrame pericárdico. Calcificaciones coronarias y en anillo mitral. Grandes vasos mediastínicos de calibre conservado. Calcificaciones parietales aórticas y en troncos supraaórticos. No se observa adenopatías mediastínicas. La columna dorsal presenta cambios degenerativos disco-osteofíticos multisegmentarios. No hay evidencia de lesiones traumáticas ni destructivas. El cuerpo vertebral de T10 se identifica un hemangioma. Marcapasos en región pectoral izquierda con electrodos con extremos distales en aurícula y ventrículo derechos.
IMPRESIÓN: Derrame pleural bilateral de moderada cuantía a izquierda. Cardiomegalia. Ateromatosis coronaria y aórtica.